TC de tórax

Descripción de hallazgos:
Vía aérea principal permeable. No se observa condensaciones ni nódulos pulmonares sospechosos. No se observa derrame pleural. Grandes vasos mediastínicos permeables y de calibre conservado. Placas de ateroma parcialmente calcificadas aórticas y en troncos supraaórticos. Corazón de tamaño normal. Calcificaciones coronarias. No se observa derrame pericárdico. Linfonodos prevasculares derechos de hasta 9 mm. Adenopatía retropectoral izquierda de 18 mm. En el retroperitoneo y en la raíz del mesenterio se observa una masa con densidad partes blandas que engloba las estructuras vasculares y se extiende a las regiones retrocrurales. Esto se acompaña de moderada dilatación de las pelvis renales. Pequeños nódulos tiroideos bilaterales hipodensos. No se observa lesiones óseas de aspecto agresivo en el esqueleto torácico. Calcificaciones en la superficie hepática. Pequeña calcificación mamaria izquierda, inespecífica.

Impresión:
Tejido partes blandas retroperitoneal, que puede ser de origen linfoproliferativo. Adenopatías prevasculares derechas y retropectorales izquierdas. Ateromatosis aortocoronaria. Pequeños nódulos tiroideos bilaterales. Moderada hidronefrosis bilateral.